TC de tórax

Descripción de hallazgos:
Árbol traqueo-bronquial principal permeable. Leve engrosamiento bronquial difuso. No se observan imágenes de condensación ni nódulos sospechosos. Opacidades en vidrio esmerilado peribroncovasculares en regiones apicales de los lóbulos superiores, más marcados a izquierda. Atelectasias subsegmentarias en lóbulos inferiores y língula. Leve derrame pleural bilateral. Corazón de tamaño normal. El tronco de la arteria pulmonar mide 30 mm. Restantes grandes vasos mediastínicos de trayecto y calibre normales. Catéter PICC line izquierdo con el extremo distal en la vena cava superior. No se observan linfonodos mediastínicos ni hiliares aumentados de tamaño. Adenopatía en la cadena mamaria interna izquierda de 7 mm. Esqueleto torácico sin lesiones de aspecto agresivo. Fracturas antiguas de los arcos posteriores de las décima y undécima costillas izquierdas y clavicular derecha. Ginecomastia bilateral.

Impresión:
Opacidades en vidrio esmerilado de los lóbulos superiores, de predominio izquierdo, inespecíficas. Leve derrame pleural bilateral. Adenopatía de la cadena mamaria interna izquierda.